TC de tórax
Hallazgos: Árbol traqueo-bronquial principal permeable No se observa focos de condensación ni nódulos sospechosos. Mínimo enfisema paraseptal. Fino retículo subpleural bilateral, mayor en lóbulos inferiores, inespecífico. Leve derrame pleural derecho. Leve derrame pericárdico. Corazón de tamaño aumentado. Extensa calcificación del anillo mitral. Arteria pulmonar de calibre aumentado, mide 33 mm. Aorta de calibre normal. Gruesas calcificaciones en la raíz aórtica y calcificaciones en aorta ascendente distal, arco aórtico, aorta descendente y vasos supraaórticos. Calcificación de arterias coronarias. No se observa linfonodos mediastínicos aumentado de tamaño. Esqueleto torácico sin lesiones traumáticas ni destructivas.
Impresión diagnóstica: Leve derrame pericárdico y leve derrame pleural derecho. Ateromatosis cálcica aorto-coronaria y de vasos supraaórticos. Dilatación de la arteria pulmonar. Signos de valvulopatía mitroaórtica. Cardiomegalia.